Tomografía computada de tórax

Descripción de hallazgos:
Árbol tráqueo-bronquial principal permeable. No se observa condensaciones. No se observa nódulos pulmonares mayores a 4 mm. Superficies pleurales y pericardio sin alteraciones. Aorta y arteria pulmonar de trayecto y calibre y conservados. No se observa linfonodos mediastínicos aumentados de tamaño. Tejido tímico en el espacio prevascular, sin cambios. Esqueleto torácico sin lesiones traumáticas ni infiltrativas evidentes.

Impresión:
Sin evidencias de diseminación neoplásica.